Hallazgos:
Aorta torácica y troncos supraaórticos permeables, de calibre y trayecto conservados. Calcificaciones parietales de la aorta. Tronco de la arteria pulmonar de calibre normal, mide 25 mm de diámetro. No se identifican trombos en sus ramas principales. Corazón de tamaño normal. Calcificaciones coronarias. No se observa derrame pericárdico. No se identifican linfonodos mediastínicos, hiliares ni axilares aumentados de tamaño. Severo derrame pleural derecho de contenido heterogéneo, en su porción declive presenta imágenes hiperdensas sugerentes de coágulos. No se identifica derrame pleural izquierdo. Árbol traqueo-bronquial principal permeable. Atelectasia completa del segmento posterior y anterior del LSD, del LM y del LID. Se observa una masa polilobulada de márgenes bien definidos, con realce homogéneo , de epicentro en el segmento posterior del lóbulo superior derecho. La masa mide 75 x 54 x 85 mm en sus diámetros mayores, e impresiona no invadir estructuras vasculares ni bronquiales del hilio derecho. Lesión osteolítica redondeada de 32 mm en el cuerpo vertebral de T11. Nódulos tiroideos izquierdos (2), el mayor de 20 mm.

Impresión diagnóstica:
Masa pulmonar de lóbulo superior derecho de aspecto neoplásico, asociado a severo derrame pleural derecho con imágenes sugerentes de coágulos. Atelectasia completa casi total del lóbulo pulmonar derecho. Lesión osteolítica del cuerpo vertebral de T11, de aspecto agresivo. Nódulos tiroideos izquierdos. Ateromatosis aortocoronaria.